TC DE TÓRAX

HALLAZGOS:
Árbol traqueo-bronquial principal permeable. No se observa imágenes de condensación. Persisten micronódulos subpleurales en ambos lóbulos superiores de aspecto inespecífico, sin cambios. No se observa nódulos pulmonares sospechosos. Ateromatosis parcialmente calcificadas parietales aórticas y en el origen de los vasos supraaórticos, sin determinar estenosis significativa. Arteria subclavia derecha aberrante como variante anatómica. Tortuosidad de aorta descendente No se observa linfonodos mediastínicos, hiliares ni axilares aumentados de tamaño. Linfonodo parcialmente calcificado paraaórtico sin cambios. Reservorio de quimioterapia sobre la superficie del músculo pectoral derecho con extremo distal del catéter en vena cava superior. Esqueleto torácico sin lesiones traumáticas ni infiltrativas.

IMPRESIÓN:
Control LNH, sin evidencias de recaida. Ateromatosis aortica